TC DE TÓRAX

HALLAZGOS:
Árbol tráqueo-bronquial principal permeable. Se mantiene de similar magnitud del patrón reticular de predominio subpleural y con gradiente ápico-basal, asociado a engrosamiento septal, bronquiectasias y bronquiolectasias por tracción, con algunas áreas de panalización en los lóbulos inferiores. No se observan focos de condensación. Algunos tenues focos de relleno alveolar parcheados, bilaterales, sin cambios significativos con respecto a estudio previo. Superficie pleural y pericardio sin alteraciones. Corazón de tamaño normal. Calibre de la arteria pulmonar en límite superior. Resto de grandes vasos mediastínicos de calibre y trayecto normales. Placas calcificadas aórticas, en troncos supraaórticos y arterias coronarias. Linfonodos mediastínicos de tamaño conservado. No se identifican lesiones óseas de aspecto agresivo.

IMPRESIÓN:
Enfermedad pulmonar difusa con fibrosis con patrón de posible UIP, sin cambios significativos con respecto a estudio previo. Tenues focos de relleno alveolar bilaterales, sin cambios. Ateromatosis aórtica y coronaria.